Tomografía computada de tórax

Descripción de hallazgos:
Árbol traqueo-bronquial principal permeable. Pulmones adecuadamente insuflados, sin imágenes de condensación ni nódulos. Calcificación pulmonar puntiforme en el segmento medial del lóbulo medio, sin variaciones. Superficies pleurales y pericardio sin alteraciones. Corazón de tamaño normal. Falta de representación de las venas yugular interna y braquiocefálica izquierdas, con desarrollo de colaterales en el mediastino superior y en la pared torácica. Restantes vasos del mediastino permeables y de calibre conservado. Escasas calcificaciones parietales aórticas. Linfonodos prevascular izquierdo de 9 mm, sin cambios. Esqueleto torácico sin lesiones infiltrativas evidentes. Secuelas de fracturas costales posteriores izquierdas. Exostosis del primer arco costal derecho. Catéter con reservorio en región pectoral derecha y extremo distal en aurícula derecha. Persisten las múltiples imágenes hipodensas hepáticas bilaterales, de aspecto quístico. Nódulo suprarrenal izquierdo, de 12 mm, sin cambios.

Impresión:
Examen sin evidencia de diseminación torácica de primario conocido. Signos de trombosis venosa crónica yugular interna y braquiocefálica izquierdas. Ateromatosis aórtica.